Descripción de hallazgos: Tráquea y bronquios permeables, de calibre conservado. Leve enfisema paraseptal en la regiones apicales. No se observan focos de condensación ni nódulos sospechosos. No se observa derrame pleural. Aorta torácica y arteria pulmonar de calibre conservados. Placas de ateroma en la pared aórtica y en arterias coronarias. Corazón de tamaño normal. Leve cantidad líquido pericárdico. No se observan adenopatías hiliares o mediastínicas. Estructura ósea sin lesiones.
Impresión: Leve enfisema pulmonar. Aterosclerosis aórtica y coronaria.